Informe de TC de tórax
Hallazgos: Examen técnicamente adecuado, con buena opacificación de la arteria pulmonar y sus ramas. No se observa defectos de llene en el árbol arterial pulmonar compatibles con trombos. Tronco de la arteria pulmonar de calibre normal. Corazón de tamaño normal, con relación VD/VI < 1. Grandes vasos mediastínicos sin alteraciones. Ateromatosis parcialmente calcificada en aorta, coronarias y vasos supraaórticos, con placas de superficie irregular en la aorta descendente. No se observan linfonodos mediastínicos aumentados de tamaño. Superficies pleurales y pericardio sin alteraciones. Árbol traqueo-bronquial principal permeable. Engrosamiento de la pared bronquial de los segmentos basales del LID, con algunas impactaciones mucosas periféricas. No se observa focos de consolidación pulmonar. No se observa nódulos pulmonares sospechosos. Atelectasias bibasales subsegmentarias. Linfonodos mediastínicos de tamaño normal. Linfonodos axilares y retropectorales izquierdos aumentados de tamaño hasta 16 mm. Cambios degenerativos de columna dorsal. Esqueleto torácico sin lesiones traumáticas ni infiltrativas evidentes. Pequeña hernia hiatal. Marcapasos unicameral subcutáneo en zona pectoral derecha con electrodo distal en ventrículo derecho. Catéter central izquierdo con extremo distal insinuado en aurícula derecha.
Impresión: Examen sin evidencias de tromboembolismo pulmonar. Adenopatías axilares izquierdas. Ateromatosis aortocoronaria.